TC de tórax
Hallazgos: Árbol traqueo-bronquial principal permeable. Pulmones adecuadamente insuflados, sin imágenes de condensación. Mínimo enfisema apico-posterior derecho. Tres nódulos de 3 mm en el lóbulo superior derecho (imagen 82, 97 y 100) Nódulo de 7 mm en segmento lateral de lóbulo medio (imagen 185). Nódulo de 3 mm en el lóbulo superior izquierdo (imagen 130). Nódulo de 6 mm en el segmento superior de la língula (imagen 150). nódulo de 3 mm en el lóbulo inferior izquierdo (imagen 218). Superficies pleurales y pericardio sin alteraciones. Corazón de tamaño normal. Grandes vasos mediastínicos de trayecto y calibre normal. No se observan linfonodos mediastínicos aumentados de tamaño. Osteofitos dorsales y disminución de amplitud de espacios discales. No se observan lesiones óseas de aspecto agresivo.
Impresión diagnóstica: Nódulos pulmonares bilaterales con aspecto de lesiones metastásicas.